Informe de TC de tórax

Hallazgos:
Obs vasculitis ¿granulomatosis de Wegener?. Hallazgos. Vía aérea central permeable. Aumento grosor de la pared bronquial. Diminución de volumen del pulmón izquierdo, particularmente del lóbulo superior donde se observan estructuras bronquiales agrupadas y dilatadas. En ambos pulmones se observa zonas hiperlúcidas con vasos de menor calibre y número . Escasas densidades lineales de aspecto residual en el pulmón derecho. Nódulo sólido poligonal de es 5 mm en segmento anterior de lóbulo superior derecho con aspecto de linfonodo intrapulmonar. Aorta y tronco arteria pulmonar de calibre normales. No se observa linfonodos mediastínicos aumentados de tamaño. Corazón de tamaño normal. No se observa derrame pericárdico.

Impresión:
Hallazgos compatibles con enfermedad la vía aérea caracterizada por aumento de grosor de las paredes, bronquiectasias en el lóbulo superior izquierdo y signos sugerentes de bronquiolitis constrictiva.